Tomografía computada de tórax
Hallazgos: Traquea y bronquios principales permeables y de calibre conservado. En el parénquima pulmonar no se observan nódulos ni focos de condensación. Bandas atelectásicas basales bilaterales. Superficies pleurales normales. Grandes vasos de configuración y calibre conservado. Corazón de tamaño normal. En el mediastino se observan varios linfonodos, todos ellos menores de 1 cm. Glándulas suprarrenales normales. En la estructura ósea destaca múltiples lesiones líticas en los cuerpos vertebrales compatibles con implantes secundarios.
Impresión: Bandas atelectásicas basales bilaterales. Lesiones líticas vertebrales con aspecto de implantes secundarios.